Informe de TC de tórax
Descripción de hallazgos: Tráquea y bronquios principales permeables. Pulmones bien insuflados. Persisten numerosos nódulos pulmonares bilaterales y focos de ocupación del espacio aéreo. Algunos impresionan de menor volumen que en estudio previo. Por ej una lesión en el LSD que media 39 mm, mide 36 mm, otra de en este mismo lóbulo de 36 mm, mide 33 mm y un nódulo del lóbulo medio de 37 mm, mide 31 en el mismo eje. Grandes vasos mediastínicos de calibre normal. Ateromatosis cálcica de la aorta Superficies pleurales y pericardio sin alteraciones. Las adenopatías hiliares y mediastínicas han disminuido de tamaño. Por ej la subcarinal que medía 31 mm, mide 17 mm y una adenopatía paratraqueal de 23 mm, mide 17 mm. Corazón de tamaño normal. No se observa derrame pericárdico. Persiste lesión a nivel esternal y en octavo arco costal derecho. La lesión del cuerpo esternal se observa de menor tamaño su componente de partes blandas. Las lesiones óseas de ambas escápulas se observan sin cambios
Impresión: Leve disminución de tamaño de algunos de los nódulos pulmonares al comparar con estudio anterior. Adenopatías hiliares y mediastínicas de menor tamaño que en estudio anterior. Lesiones óseas líticas metastásicas. Disminución del componente de partes blandas de la lesión en cuerpo esternal. Ateromatosis cálcica aórtica.